Hallazgos: Examen con artefacto de movimiento, lo que disminuye la sensibilidad del estudio; con adecuada opacificación de la arteria pulmonar y sus ramas. Se observan defectos de llene centrales, compatibles con trombos de aspecto agudo, en la arteria pulmonar derecha, rama para el LID con extensión a ramas segmentarias posterior y lateral y rama para el LSD con extensión a ramas segmentarias anterior y posterior. Otro defecto de llenado en la rama para el LSI.Tronco de la arteria pulmonar de 28 mm de diámetro. La aorta ascendente mide 36 mm. de diametro. Cámaras cardiacas de tamaño conservado, relación VD/VI > 1. Grandes vasos mediastínicos con disposicion normal.. Elongación de vasos supra aórticos. Placas de ateroma calcificada, a nivel del cayado aórtico, vasos supra aórticos y arterias coronarias. No se observa linfonodos mediastínicos aumentados de tamaño. Árbol traqueo-bronquial principal permeable. Pulmones hipoinsuflados. No se observa imágenes de condensación ni nódulos mayores a 5 mm. Atelectasias subsegmentarias basales izquierdas. Área de enfisema basal izquierdo. Superficies pleurales y pericardio sin alteraciones. Esqueleto torácico sin lesiones traumáticas ni infiltrativas evidentes. Hernia hiatal, con ascenso del cuerpo y fondo gástrico. Nódulo suprarrenal izquierdo, de 6 mm. con atenuación de 24 UH en fase no contrastada y 90 UH en fase portal. Cálculo de 3 mm en riñón derecho, no obstructivo.
Impresión diagnóstica: Hallazgos compatibles con tromboembolismo pulmonar de aspecto agudo, bilateral, con signos de sobrecarga de cavidades derechas. Ateromatosis aórtica, de vasos supraaórticos y arterias coronarias. Nódulo suprarrenal izquierdo, de comportamiento no adenoma, de parcial caracterización en este estudio sin fase tardía. Hernia hiatal. Litiasis renal derecha, no obstructiva.